Informe de TC de tórax

Hallazgos:
Se obtuvo buena representación del tronco y las ramas de la arteria pulmonar. No se observan defectos de llenado sugerentes de trombos. Calibre del tronco de la arteria pulmonar alcanza 2,9 cm. La relación entre el diámetro del ventrículo derecho y el ventrículo izquierdo es mayor a 1. No se observa derrame pericárdico ni derrame pleural. El calibre de las arterias bronquiales se encuentra dentro de lo normal. A nivel del parénquima pulmonar se observa marcado panal de abeja difuso mas de predominio periférico y basal, asociado a atenuación en vidrio esmerilado difusa. No se observan focos de condensación. Múltiples adenopatias mediastínicas en ventana aorto-pulmonar, pretraqueales, paratraqueales derechas, y subcarinales.

Impresión diagnóstica:
Examen negativo para TEP. Hallazgos compatibles con patrón UIP, asociado a signos de hipertensión pulmonar y sobrecarga derecha.